TC DE TÓRAX

DESCRIPCIÓN DE HALLAZGOS:
Árbol traqueo-bronquial principal permeable. Opacidades reticulares y en vidrio esmerilado periféricas en la língula, lóbulo medio y segmentos basales de los lóbulos inferiores, predominantemente a derecha, con escasas bronquiolectasias por tracción, que persisten en adquisición en prono. No se observa panalización. No se identifica focos de condensación. Nódulo sólido poligonal de 9 mm en la cisura menor (imagen 124), compatible con linfonodo intrapulmonar. No se observa nódulos pulmonares sospechosos. Superficies pleurales y pericardio sin alteraciones. Corazón de tamaño normal. Grandes vasos mediastínicos de trayecto y calibre normales. No se observa linfonodos mediastínicos aumentados de tamaño. Esqueleto torácico sin lesiones traumáticas ni infiltrativas evidentes.

IMPRESIÓN:
Hallazgos compatibles con enfermedad pulmonar intersticial leve, de patrón inespecífico.